Informe de TC de tórax
Hallazgos: Árbol traqueo bronquial principal permeable, con engrosamiento bronquial difuso y dilatación en lóbulos inferiores y lóbulo medio. Foco de consolidación en el segmento medial del lóbulo medio y segmentos basales posteriores de los lóbulos inferiores, mayor en el izquierdo, asociado a nódulos de distribución centrolobulillar, con morfología de árbol en brote, que comprometen de forma simétrica principalmente los segmentos basales posteriores de lóbulos inferiores y, en menor medida, segmentos anteriores de lóbulos inferiores, lóbulo medio, língula y lóbulo superior derecho. Opacidades en vidrio esmerilado parcheadas que comprometen los lóbulos superiores y en menor medida segmentos superiores de lóbulos inferiores. Algunas zonas del parénquima presentan menor densidad y disminución del número estructuras vasculares. No se observa nódulos pulmonares de carácter sospechoso. Superficie pleural y pericardio sin alteraciones. Corazón de tamaño normal. Grandes vasos mediastínicos de trayecto y calibre normal. El tronco de la arteria pulmonar mide 20 mm. No observo linfonodos mediastínicos mayores a 10 mm. No se observa lesiones óseas destructivas. Secuela de fractura de 4° y 5° costilla derecha y 6° izquierda. Espondilosis dorsal.
Impresión: Focos de condensación y hallazgos compatibles con bronquiolitis infecciosa bilaterales. Algunos signos sugerentes de bronquiolitis constrictiva.